Informe de TC de tórax

Descripción de hallazgos:
Árbol traqueo-bronquial principal permeable. Múltiples focos de condensación y en vidrio esmerilado predominantemente periférico, en todos los lóbulos pulmonares, algunos peribroncovasculares y mayor hacia las bases, con algunas bandas parenquimatosas. No se observa derrame pleural. Corazón impresiona levemente aumentado de tamaño a expensas de cámaras cardíacas izquierdas. Superficie pericárdica sin alteraciones. Placas de ateroma calcificadas en arterias coronarias. Grandes vasos mediastínicos de calibre conservados. Adenopatía paratraqueal inferior derecha de hasta 10 mm. En el esqueleto torácico no se observan lesiones óseas destructivas. Cambios degenerativos dorsales. Densidad hepática disminuida en forma difusa.

Impresión:
Neumopatía multifocal, con hallazgos altamente sospechosos de neumonía por COVID 19. Adenopatía paratraqueal inferior derecha, de aspecto reactiva. Cardiomegalia. Ateromatosis coronaria. Esteatosis hepática.